TC de tórax
Descripción de hallazgos: Examen técnicamente adecuado con buena opacificación de la arteria pulmonar y sus ramas. No se observan defectos de llene central compatible con trombos. Tronco de la arteria pulmonar mide 24 mm. Corazón aumentado de tamaño a expensas de las cavidades cardíacas derechas. Relación VD/VI mayor a 1. Grandes vasos mediastínicos de trayecto y calibre conservados. Ateromatosis cálcica en el arco aórtico. No se observan linfonodos mediastínicos aumentados de tamaño, se identifica linfonodo paracardíaco de 9 mm. Superficies pleurales sin alteraciones. No se observa derrame pericárdico. Árbol tráqueo bronquial principal permeable. Artefacto por movimiento respiratorio hacia las bases pulmonares. Opacidades en vidrio esmerilado bilaterales de distribución difusa en los lóbulos inferiores, lo cual puede estar dado por fenómeno hipoventilatorio. No se observa focos de condensación. Nódulo pulmonar de 4 mm. ubicado en el segmento lateral del lóbulo medio (imagen 152). No se observa lesiones óseas traumáticas ni destructivas. Nódulo mamario derecho de 23 x18 mm. Nódulos mamarios calcificados bilaterales.
Impresión: Examen sin evidencia de tromboembolismo pulmonar. Nódulo pulmonar derecho de naturaleza indeterminada. Cardiomegalia. Ateromatosis aórtica.